HALLAZGOS: Árbol tráqueo-bronquial principal permeable. Grandes vasos mediastínicos de trayecto y calibre normal. Aorta ascendente de 28 mm, descendente de 22 mm y tronco de la pulmonar de 22 mm. Pulmones bien insuflados, sin imágenes de condensación. Pequeñas áreas reticulares periféricas en segmento basales de lóbulo inferior izquierdo, inespecíficas. Tres nódulos calcificados de 4 mm en segmento apical derecho. No se observa derrame pleural. No se observa linfonodos mediastínicos aumentados de tamaño. Corazón de tamaño normal.
IMPRESIÓN DIAGNÓSTICA: Nódulo calcificados de naturaleza benigna.